Descripción de hallazgos: Tráquea y bronquios principales permeables. Nódulo calcificado de 3 mm en el segmento apical del lóbulo superior derecho. No observo nódulos no calcificados. No observo áreas de condensación ni signos de enfermedad intersticial. Aorta elongada, de calibre normal, con calcificaciones a nivel del cayado. Arteria pulmonar de calibre normal. Corazón presenta aumento de tamaño de la aurícula izquierda. No observo alteraciones pericárdicas. No observo adenopatías mediastínicas. Leve dilatación del esófago torácico sin evidente engrosamiento parietal. Acentuados cambios degenerativos en la columna dorsal con prominentes osteofitos.
Impresión diagnóstica: Examen sin evidencias de extensión intratorácica en su enfermedad de base.